TC de tórax
Descripción de hallazgos: Vía aérea principal permeable. No se observan imágenes de condensación. Pequeñas bandas atelectásicas basales derechas. Opacidades reticulares bibasales que impresionan de origen hipoventilatorio. Nódulos pulmonares sin cambios significativos respecto a examen previo (imagen 38, imagen 88, imagen 199). No se observa derrame pleural ni neumotórax,. Grandes vasos mediastínicos de trayecto y calibre normales. Corazón de tamaño normal. No se observa derrame pericárdico. Algunos linfonodos subaórtico y paratraqueales y carinales levemente aumentados de tamaño, miden hasta 10 mm. En cortes de abdomen se observa aerobilia y presencia de un stent a nivel de colédoco intrapancreático. Lesiones focales hipodensas hepáticas. Se visualiza parcialmente en la pared de las partes blandas de la pared torácica a nivel hepático una colección de aproximadamente 8 cm por 2 cm.
Impresión: Nódulos pulmonares sin cambios significativos respecto a examen previo. Algunos linfonodos mediastínicos aumentados de tamaño. Colección en la pared torácica parcialmente visualizada que se sugiere estudiar con tomografía computada de abdomen con contraste.